TC DE TÓRAX
DESCRIPCIÓN DE HALLAZGOS: Se obtuvo una adecuada presentación del territorio arterial pulmonar mediante la inyección de medio de contraste, el tronco de la arteria pulmonar es de calibre normal, alcanzado 2,7 cm, y no presenta defectos de llene hasta el nivel segmentario. Se observa un drenaje pulmonar venoso anómalo, consistente en que la vena pulmonar superior izquierda drena hacia el tronco venoso braquiocefalico izquierdo, el que a su vez drena a la vena cava superior. Resto de las venas pulmonares con drenaje habitual a aurícula izquierda. Vena cava superior derecha permeable, vía venosa central por vía supraclavia derecha, con extremo distal a nivel de la vena cava superior. Vena cava inferior normosituada y de calibre normal. Corazón de tamaño normal. No hay adenopatías mediastínicas. Árbol traqueo bronquial principal permeable. Pulmones poco insuflados, con bandas atelectásicas en ambas bases y opacidad de aspecto hipoventilatorio en la porción dependiente de ambos lóbulo inferiores. No se observa neumotórax ni derrame pleural.
IMPRESIÓN: Sin evidencias de trombo embolismo pulmonar actual. Drenaje venoso anómalo parcial. Atelectasias bi basales.